TOMOGRAFÍA COMPUTADA DE TÓRAX

HALLAZGOS:
Vía aérea central permeable. Nódulo pulmonar de 4 mm en segmento posterior del lóbulo superior derecho. A izquierda se observan dos nódulos pequeños, de 5 mm en segmento apicoposterior del lóbulo superior y otro de 6 mm en el segmento superior del lóbulo inferior. No se observan condensaciones pulmonares. Presenta algunas áreas mal definidas de opacidades en vidrio esmerilado. Atelectasias bibasales asociadas a leve derrame pleural bilateral. No se observa neumotorax. No se observa linfonodos mediastínicos aumentados de tamaño. Grandes vasos mediastínicos de trayecto y calibre normal. Corazón de tamaño normal. Sonda enteral avanzada a abdomen.

IMPRESIÓN:
Pequeños nódulos pulmonares bilaterales de naturaleza indeterminada. Leve derrame pleural bilateral asociado a atelectasias pasivas.